Hallazgos:
Se compara con TAC previo del 05-06- 2010. La masa del lóbulo inferior derecho ha aumentado de tamaño de 2,9 a 3,3 cm. También han aumentado de tamaño la mayoría de los nódulos pulmonares satélites a la masa en este lóbulo, así como algunos nódulos periféricos en el lóbulo superior derecho. Las opacidades en vidrio esmerilado visible en ambos pulmones en TAC previo han desaparecido. El patrón reticular periférico de ambos pulmones no ha variado. La adenopatía hiliar derecha no ha cambiado significativamente de tamaño.

Impresión:
Aumento de tamaño de la masa pulmonar del lóbulo inferior derecho y de los nódulos pulmonares compatibles con metástasis. Desaparición del patrón de atenuación en vidrio esmerilado.